Informe de TC de tórax

Descripción de hallazgos:
Se logra adecuado contraste a nivel de arteria pulmonar y ramas segmentarias. No se observan defectos de llene sugerentes de trombos. Arteria pulmonar a nivel de la bifurcación de calibre normal. Cámaras cardiacas de tamaño normal, sin desviación de septo y con relación VD/VI menor a 1. Árbol tráqueo-bronquial principal permeable. Grandes vasos mediastínicos de trayecto y calibre normal. Ateromatosis calcica de aorta toracica de escasa cuantia. Pulmones bien insuflados. Condensacion subsegmentaria escasa basal izquierda, posiblemente atelectasica pasiva secundaria a elevacion diafragmatica. No se observa derrame pleural. No se observa linfonodos mediastínicos aumentados de tamaño. Ascitis moderada, con elevacion de diafragma izquierdo (paralisis?)

Impresión:
Examen sin evidencias de tromboembolismo pulmonar. Condensacion subsegmentaria escasa basal izquierda, posiblemente atelectasica pasiva secundaria a elevacion diafragmatica Ascitis moderada.